TC de tórax

Antecedentes clínicos:
Bronquiectasias.

Hallazgos:
En ambos pulmones se observan bronquiectasias cilíndricas en todos los lóbulos. En el segmento posterior del lóbulo superior derecho las bronquiectasias se observan de mayor tamaño, agrupadas y arrosariadas, alcanzan hasta la periferia pulmonar. El parénquima adyacente presenta atelectasias lineales y en relación a una de las bronquiectasias se visualiza un área de ocupación del espacio aéreo, que ocupa parte del parénquima y del bronquio, lo que puede sugerir cambios inflamatorios a este nivel. Algunos nódulos pulmonares, el mayor de ellos subpleurales en la base izquierda de 7 mm (imagen 182). Superficies pleurales normales. Aorta torácica y arteria pulmonar de calibre conservado. Corazón de tamaño normal. No se observan adenopatías hiliares o mediastínicas. Linfonodos cervicales inferiores y axilares normales. Pequeño nódulo tiroideo derecho menor de 10 mm. Estructura ósea sin lesiones destructivas o infiltrativas.

Impresión:
Bronquiectasias cilíndricas bilaterales. Bronquiectasias arrosariadas, agrupadas y de mayor diámetro en el segmento posterior de lóbulo superior derecho. Pequeño foco ocupación del espacio aéreo periférico a este nivel que sugiere cambios inflamatorios asociados.